Hallazgos:
Vía aérea principal permeable. No se identifica imágenes de condensación ni nódulos sospechosos. Atelectasia subsegmentaria lingular. Quiste del espacio aéreo aislado en el segmento superior del lóbulo inferior izquierdo. No se identifica derrame pleural. Corazón de tamaño normal. Ateromatosis calcificada de vasos coronarios. No se observa derrame pericárdico. Aumento de calibre de la arteria pulmonar derecha, mide 31 mm y de arterias segmentarias. Ateromatosis calcificada del arco aórtico. No se identifican adenopatías mediastínicas. Aumento de la atenuación del tejido adiposo del mediastino prevascular, mediastino medio y periesofágico, sin colecciones. Esófago de sobre conservado. Pequeña hernia hiatal. Esqueleto sin lesiones infiltrativas. Pared torácica: Aumento atenuación del tejido adiposo en la región cervical inferior. Nódulo hipodenso en el lóbulo tiroideo derecho de 5 mm. Imagen hipovascular de la periferia segmento hepático II. Imagen nodular calcificada, parcialmente definida, en el segmento VII de 17 mm.

Impresión:
Aumento de la atenuación del tejido adiposo en el mediastino, de aspecto inflamatorio, compatible con mediastinitis. Ateromatosis calcificada aórtica y vasos coronarios.